TC DE TÓRAX
HALLAZGOS: Árbol traqueo bronquial principal permeable. No han aparecido focos de condensación ni nódulos sospechosos. Superficies pleurales y pericardio sin alteraciones. Corazón de tamaño normal. Cambios postquirúrgicos de revascularización miocárdica. Calcificaciones coronarias. Grandes vasos mediastínicos de calibres y trayectos conservados. Arteria vertebral izquierda nace de del arco aórtico como variante anatómica, presenta placa de ateroma mixta que impresiona estenosar significativamente en el origen. Ateromatosis aórtica y de vasos supraaórticos. No se observan linfonodos mediastínicos ni hiliares aumentados de tamaño. Espondilosis multisegmentaria. No se observa lesiones óseas de aspecto agresivo. Alambres de esternotomía continuos.
IMPRESIÓN: Sin evidencia de diseminación torácica. Placa de ateroma que impresiona estenosar significativamente el origen de la arteria vertebral izquierda que nace desde el arco aórtico. Resto sin cambios significativos que consignar.